TOMOGRAFÍA COMPUTADA DE TÓRAX
HALLAZGOS: Aorta torácica de calibre y trayecto conservados en todos sus segmentos, la aorta ascendente mide 30 mm, la descendente 26 mm. Tronco de la arteria pulmonar de 25 mm de diámetro. Corazón de tamaño normal. Linfonodos mediastínicos de tamaño normal. Superficies pleurales y pericardio sin alteraciones. Árbol traqueo-bronquial principal permeable. Pulmones adecuadamente insuflados, sin imágenes de condensación ni nódulos. Algunas opacidades en vidrio esmerilado bibasales, insepecíficas. Aorta abdominal y arterias iliacas comunes, iliacas internas e iliacas externas permeables y de calibre conservado. Algunas placas marginales calcificadas aorto-iliacas. Tronco celiaco y arteria mesentérica superior permeables, sin áreas de estenosis. Arteria mesentérica inferior permeable. Arterias renales permeables, de calibre conservado, sin áreas de estenosis. No se observan formaciones aneurismáticas. Eje porto-espleno-mesentérico y venas hepáticas permeables. Vena cava inferior y venas iliacas comunes, iliacas internas e iliacas externas permeables, de calibre y trayecto normales. Hígado de forma, tamaño y densidad normales, Se identifica una lesión quística, de aspecto simple en el segmento VII, mide 38 mm. Vía biliar de calibre normal. No se visualiza la vesícula biliar. Páncreas, bazo, riñones y glándulas suprarrenales de forma y tamaño normales. No se observa nefrolitiasis ni hidronefrosis. Vejiga parcialmente distendida, con contenido homogéneo. Útero de tamaño normal. No se observan masas anexiales. Estómago poco distendido. Intestino delgado y colon de disposición y calibre normales. Algunos divertículos de colon sigmoides, sin signos de complicación. No se observa líquido libre peritoneal ni linfonodos retroperitoneales mayores a 10 mm. NO se observan lesiones óseas traumáticas ni destructivas.
IMPRESIÓN DIAGNÓSTICA: Quite hepático de aspecto simple. Divertículos de colon no complicados Opacidades pulmonares bibasales, inespecíficas.